Hallazgos:
Adecuado contraste de la arteria pulmonar y sus ramas, no se observaron defectos de llenado que sugieran trombos. Tronco arterial pulmonar de calibre normal, mide 24 mm. Corazón de tamaño normal. Leve cantidad de líquido pericárdico. Aorta torácica permeable y de calibre normal. Moderado derrame pleural bilateral, con densidad líquido y sin signos de loculación. No se observa adenopatías. Vía aérea principal permeable, con secreciones en el lumen de la tráquea. Extensos focos de condensación y vidrio esmerilado con predominio en los lóbulos superiores, perihiliares y otros periféricos, con algunos áreas de respeto lobulillar. Atelectasia parcial de los lóbulos inferiores. Leve enfisema pulmonar paraseptal y trazas de enfisema centroacinar. Reservorio de quimioterapia subcutáneo en pared torácica anterior derecha, con extremo de catéter en vena cava superior. Catéter central periférico derecho con extremo en aurícula derecha. No se observa lesiones óseas de carácter agresivo.

Impresión diagnóstica:
Sin evidencias de tromboembolismo pulmonar. Extensa condensación y vidrio esmerilado de predominio superior, puede ser de origen infeccioso o corresponder a daño alveolar difuso. Derrame pleural bilateral moderado. Enfisema pulmonar.